Tomografía computada de tórax
Hallazgos: Examen técnicamente limitado por artefacto de movimiento. Se observan defectos de llene en ramas arteriales pulmonares para los segmentos basales del LID compatibles con trombos. Árbol traqueo-bronquial principal permeable. Tenues opacidades en vidrio esmerilado basales izquierdas. Atelectasias subsegmentarias basales izquierdas. Nódulo de 4mm en el segmento basal lateral del lóbulo inferior izquierdo. Superficies pleurales y pericardio sin alteraciones. Corazón de tamaño normal, con relación VD/VI <1. El tronco de la arteria pulmonar mide aproximadamente 31mm de diámetro. Ateromatosis áortica y de tromcos supraaórticos. No se observan linfonodos mediastínicos aumentados de tamaño. Esqueleto torácico sin lesiones traumáticas ni infiltrativas evidentes. Nódulo tiroídeo hipodenso derecho de 10mm. Incidentalmente en absomen se observa aerobilia y una lesión de aspecto quístico hepática de 11 mm
Impresión diagnóstica: Signos de tromboembolismo pulmonar agudo segmentarios basales del LID, sin evidencias de sobrecarga ventricular derecha. Nódulo pulmonar basal izquierdo de aspecto indeterminado. Nódulo tiroídeo derecho que se sugiere caracterizar con ecografía.